Informe de TC de tórax
Descripción de hallazgos: Tráquea y bronquios principales permeables. Han aparecido varios nódulos pulmonares (se contabilizan al menos 15). Los dos de mayor tamaño se ubican en el segmento superior del lobulo inferior izquierdo, de 9 y 10 mm de diámetro. Opacidad triangular de base pleural en el lóbulo superior derecho, de 8 mm de diámetro, sin variaciones. En ambos lóbulos inferiores se han hecho evidentes algunos septos interlobulillares Han aumentado de tamaño dos linfonodos paratraqueales inferiores derechos (medían 5 mm en el eje menor y actualmente miden 8 mm). Ambos troncos venosos braquiocefálicos se observan trombosados. El catéter de quimioterapia tiene su extremo distal en el tronco venoso braquiocefálico izquierdo. Abundante circulación colateral a través de la cual llega el medio de contraste al sistema venoso acigos. Corazón de tamaño normal. Discreto engrosamiento nodular del pericardio.
Impresión: Control de Ca gástrico. Numerosos nódulos pulmonares compatibles con metástasis. Adenopatías mediastínicas. Trombosis de los troncos venosos braquiocefálicos.